Tomografía computada de tórax

Hallazgos:
Arbol tráqueo principal permeable. Vasos mediastínicos de calibre y trayecto conservado. Pulmones adecuadamente insuflados. Persisten los focos de condensación en los segmentos basales de ambos lóbulos inferiores agregándose un mayor compromiso atelectásico, sin obstrucción bronquial. Bandas atelectásica en el lóbulo medio. Persisten nódulos menores a 4 mm, sin variación. Corazón de tamaño normal, presenta calcificación de anillo mitrálico. Ateromatosis de aorta torácica. No se identifica derrame pleural. Cambios de aspecto degenerativo en columna torácica. Sutura esternotomía metálica.

Impresión diagnóstica:
Condensaciones bibasales persistentes, asociado a mayor compromiso atelectásico. Considerar neumonia organizada dentro de los diagnósticos diferenciales.